Hallazgos: Aorta torácica permeable de calibre normal, sin flap de disección, hematoma intramural ni cambios inflamatorios perivasculares. Presenta escasas placas de ateroma parcialmente calcificadas. Tronco arterial pulmonar permeable y de calibre normal, sin trombos en sus ramas principales. Arterias bronquiales prominentes y tortuosas desde el arco aórtico y la aorta descendente proximal, no mayores de 2 mm. Corazón de tamaño de mente aumentado, con dilatación de las aurículas, sin derrame pericárdico. Calcificaciones coronarias. No se identifica adenopatías. Leve derrame pleural bilateral, algo mayor a izquierda. Traqueal permeable. Engrosamiento difuso de las paredes bronquiales. Bronquiectasias en lóbulo medio y língula. Ocupación parcial del lumen de los bronquios para la língula y lóbulo inferior izquierdo, espontáneamente hiperdenso en algunas zonas. También hay algunas impactaciones mucosas de la vía aérea periférica y pequeños nódulos centrolobulillares y áreas de relleno alveolar en la periferia del segmento basal lateral del lóbulo inferior derecho y posterior del lóbulo superior derecho. Focos de condensación en lóbulo medio y língula. Opacidades en vidrio esmerilado peribroncovascular en el segmento apicoposterior de lóbulo superior izquierdo, língula y lóbulo inferior izquierdo. Catéter central derecho con extremo distal en vena cava superior. No se observa alteración de la estructura ósea del noveno arco costal posterior derecho. Aerobilia.
Impresión diagnóstica: Bronquiectasias en lóbulo medio y língula. Focos de condensación bilaterales. Vidrio esmerilado en el pulmón izquierdo sugerente de hemorragia alveolar. Derrame pleural bilateral leve. Ateromatosis aortocoronaria.